Hallazgos:
Examen técnicamente adecuado, con buena opacificación de la arteria pulmonar y sus ramas. No se observan defectos de llene en el árbol arterial pulmonar compatibles con trombos. Tronco de la arteria pulmonar de 31 mm de diámetro. El resto de los grandes vasos mediastínicos de trayecto y calibre normal. Cámaras cardiacas de tamaño aumentado, de predominio derecho, con relación VD/VI < 1. Pericardio fino. Reflujo del medio de contraste vena cava y venas suprahepáticas. No se observan linfonodos mediastínicos aumentados de tamaño. Leve derrame pleural derecho. Atelectasia subsegmentaria basal derecha. Árbol traqueo-bronquial principal permeable. No se observan imágenes de condensación ni nódulos sospechosos. Opacidades en vidrio esmerilado aisladas en lóbulo superior izquierdo. Algunas áreas de atrapamiento aéreo. Esqueleto torácico sin lesiones destructivas.

Impresión:
Examen sin evidencias de tromboembolismo pulmonar. Aumento de tamaño cavidades cardíacas, de predominio derecho, asociado a signos de hipertensión pulmonar. Leve derrame pleural derecho.